Informe de TC de tórax
Hallazgos: Vía aérea principal permeable. No se observan imágenes de condensación. Se identifican numerosos nódulos pulmonares sólidos derechos en el segmento posterior de lóbulo superior derecho de 6 mm (imagen 103), segmento superior del lóbulo inferior derecho de 4 mm (imagen 127), lóbulo medio de 5 mm (imagen 168), segmento basal posterior derecho de 4 mm (imagen 205) y el de mayor tamaño en el segmento anterior del lóbulo inferior derecho que mide hasta 11 mm (imagen 179). Engrosamiento subpleural paracardíaco izquierdo de 10 mm (imagen 197), de aspecto indeterminado. Nódulos calcificados bilaterales (imagen 108, 147 y 237). benignos. Corazón de tamaño normal. Superficie pleural sin alteraciones. No se observa derrame pericárdico. Grandes vasos mediastínicos de calibre y trayecto conservados. Placas calcificadas aórticas y en arteria subclavia izquierda. No se observan adenopatías mediastínicas. Los hilios tienen contornos algo nodulares. Pueden existir adenopatías que no son evidentes en este examen sin contraste. En esqueleto torácico no se observan lesiones de aspecto agresivo.
Impresión: Numerosos nódulos sólidos pulmonares derechos y engrosamiento subpleural paracardíaco izquierdo, de aspecto sospechoso, especialmente de mayor tamaño en el lóbulo inferior derecho. Ateromatosis aórtica y de vasos supraaórticos.